TC DE TÓRAX

DESCRIPCIÓN DE HALLAZGOS:
Examen limitado por artefacto de movimiento. Árbol tráqueo-bronquial principal permeable. Imágenes de vidrio esmerilado difusas de predominio en lóbulo superior derecho y medio, y escasas en pulmón izquierdo. No se observa engrosamiento intersticio axial ni periférico. Derrame pleural bilateral moderado asociado a atelectasia pasiva de ambos lóbulos inferiores. Adenopatías paratraqueales, subcarinales y de laa ventana aorto pulmonar de hasta 15mm. Corazón aumentado de tamaño sin derrame pericárdico, calcificaciones a nivel de arterias coronarias y en anillo valvular aórtico. Grandes vasos mediastínicos de trayecto y calibre normal. Múltiples placas calcificadas parietales aórticas

IMPRESIÓN:
Enfermedad pulmonar difusa. Por la ausencia de compromiso del intersticio axial y periferico parece poco probable que se trate de un edema pulmonar cardiogénico y orienta más hacia un SDRA o neumonia multifocal.